Informe de TC de tórax

Hallazgos:
Se obtuvo buena representación del tronco y de la rama de las arterias pulmonares. No se observan defectos de llenado sugerentes de trombos. El calibre del tronco de la arteria pulmonar alcanza los 28 mm. La relación entre el diámetro del ventrículo derecho-el ventrículo izquierdo es menor a uno. Pulmones bien insuflados. El nódulo del LSI corresponde actualmente a un foco de condensación de base pleural, sin morfología nodular compatible con foco inflamatorio. El nódulo del LID ha aumentado de tamaño levemente y persiste el vidrio esmerilado periférico. Posiblemente también corresponde a un foco inflamatorio. Leve derrame pleural bilateral bibasal, asociado a opacidades compatibles con focos de condensación ya presentes en examen previo y que impresionan haber disminuido de tamaño. Opacidades lineales bibasales de aspecto secuelar. Aorta torácica, troncos arteriales supraaórticos y arteria pulmonar de calibre normal. Corazón de tamaño normal, sin derrame pericárdico. No se observa neumotórax. No se identifican linfonodos aumentados de tamaño.

Impresión:
Examen negativo para TEP. Disminución de los focos de condensación pulmonar bibasales Los nódulos pulmonares observados en estudio anterior impresionan también corresponder a focos inflamatorios, que pueden corresponder a focos de COP. Controlar. Derrame pleural bilateral leve